Tomografía computada de tórax

Descripción de hallazgos:
Vía aérea principal permeable. Trazas de enfisema pulmonar centroacinar. No se observa focos de condensación ni nódulos pulmonares, tampoco derrame pleural. Grandes vasos mediastínicos permeables y de calibre normal. Calcificaciones parietales escasas en aorta descendente. Corazón de tamaño normal, no se observa derrame pericárdico. Aumento difuso de tamaño de la glándula tiroides. No se observaron adenopatías según criterio de tamaño. Sin lesiones óseas de carácter destructivo.

Impresión:
Sin evidencias de diseminación torácica. Bocio. Mínima ateromatosis aórtica.